TOMOGRAFÍA COMPUTADA DE TÓRAX
DESCRIPCIÓN DE HALLAZGOS: Árbol tráqueo-bronquial principal permeable. Grandes vasos mediastínicos de trayecto y calibre normal. Pulmones bien insuflados, sin imágenes de condensación ni nódulos. Pequeña opacidad lineal en la periferia del segmento lingular inferior izquierdo, inespecífica. Pudiese corresponder a cicatriz o a pequeña banda atelectasica. No se observa derrame pleural o pericardico ni neumotórax. No se observa linfonodos mediastínicos aumentados de tamaño. Corazón de tamaño normal.
IMPRESIÓN DIAGNÓSTICA: Pequeña opacidad lineal en la periferia del segmento lingular inferior izquierdo, inespecífica. Pudiese corresponder a cicatriz o a pequeña banda atelectásica.